Tomografía computada de tórax

Antecedentes:
EPOC.

Descripción de hallazgos:
Tráquea y bronquios permeables. Engrosamiento bronquial bilateral. Enfisema pulmonar centrolobulillar de predominio en la regiones medias y superiores. No se observan focos de condensación ni nódulos sospechosos. Placas pleurales bilaterales, algunas de ellas con calcificación parcial, de predominio en las bases. Aorta torácica de trayecto y calibre conservado. Placas de calcio en la pared aórtica. Aumento de calibre del tronco de la arteria pulmonar, mide 33 mm. Corazón aumentado de tamaño a expensas del VI. No se observan linfonodos hiliares o mediastínicos aumentados de tamaño. Cálculo renal izquierdo de 4 mm. como hallazgo incidental. Artropatía de hombro derecho.

Impresión:
Enfisema pulmonar. Signos inflamatorios bronquiales. Cardiomegalia y aumento de calibre del tronco de la arteria pulmonar. Placas pleurales bilaterales compatibles con enfermedad pleural relacionada asbesto.